TC de tórax

Hallazgos:
Árbol traqueobronquial principal permeable. Enfisema pulmonar severo heterogéneo con predominio en lóbulos superiores, confluente en grandes bullas. Nódulos pulmonares sólidos de entre 4 y 6 mm en el lóbulo inferior izquierdo (Imágenes 249, 250, 260, 270 y 278). Nódulo sólido de 3 mm en lóbulo medio (imagen 192). Nódulos en vidrio esmerilado de 5 mm en el lóbulo medio (imagen 218, 220). Superficies pleurales y pericardio sin alteraciones. Corazón de tamaño normal. Grandes vasos mediastínicos de trayecto y calibre normales. No se observa linfonodos mediastínicos aumentados de tamaño. No se aprecia lesiones óseas traumáticas ni destructivas.

Impresión:
Nódulos pulmonares indeterminados. Enfisema pulmonar severo.